TC de tórax
Descripción de hallazgos: Árbol traqueo-bronquial principal permeable. Pulmones adecuadamente insuflados. Múltiples focos de condensación bilaterales de distribución periférica, en todos los lóbulos pulmonares. Nódulo sólido de 7 mm de diámetro en el segmento basal lateral del lóbulo inferior izquierdo (imagen 323). Engrosamientos pleuro parenquimatosos apicales bilaterales. Superficies pleurales y pericardio sin alteraciones. Corazón de tamaño normal. Grandes vasos mediastínicos de trayecto normales. Aorta ascendente dilatada, mide 40 mm de diámetro. Ateromatosis aórtica y coronaria. Adenopatía paratraqueal inferior derecha de 11 mm de diámetro. Esqueleto torácico sin lesiones agresivas.
Impresión: Hallazgos altamente sugerentes de neumonía COVID-19. Nódulo sólido en el lóbulo inferior izquierdo, de aspecto indeterminado. Ateromatosis aórtica y coronaria.